Informe de TC de tórax
Hallazgos: Se logra adecuado contraste a nivel de arteria pulmonar y ramas segmentarias. No se observan defectos de llene sugerentes de trombos. Arteria pulmonar a nivel de la bifurcación de calibre normal. Cámaras cardiacas de tamaño normal, sin desviación de septo y con relación VD/VI menor a 1. Árbol tráqueo-bronquial principal permeable. Grandes vasos mediastínicos de trayecto y calibre normal. Pulmones bien insuflados, sin imágenes de condensación. Patrón de atenuación en mosaico a nivel bilateral. Nódulo de 6mm en el segmento basal posterior del lóbulo inferior izquierdo. No se observa derrame pleural. No se observan linfonodos mediastínicos aumentados de tamaño.
Impresión: Examen negativo para tromboembolismo pulmonar. Patrón de atenuación en mosaico bilateral, de aspecto inespecífico, que puede estar en el contexto de su insuficiencia cardiaca. Nódulo de naturaleza indeterminada en la base izquierda.